TC DE TÓRAX
DESCRIPCIÓN DE HALLAZGOS: Árbol traqueo-bronquial principal permeable. No se observa focos de condensación. Enfermedad pulmonar difusa caracterizada opacidades reticulares intralobulillares corticales de predominio en lóbulos inferiores, con respeto relativo subpleural en las bases, acompañado de tenues opacidades en vidrio esmerilado y bronquiolectasias por tracción. No se observa panal. Nódulo de 5 mm en segmento lingular inferior. Quiste pulmonar basal anteromedial del lóbulo inferior izquierdo de 6 mm. No se observan linfonodos mediastínicos aumentados de tamaño. Linfonodos axilares bilaterales aumentados de tamaño hasta 23 mm a izquierda. Corazón de tamaño normal. Pericardio sin alteraciones. Grandes vasos mediastínicos de trayecto y calibre normales. No se observa derrame pleural. Esqueleto torácico sin lesiones destructivas. Calcificaciones parietales de la vesícula biliar.
IMPRESIÓN: Enfermedad pulmonar difusa con elementos de fibrosis, posiblemente en contexto de colagenopatía, con caracteres sugerentes de NSIP. Nódulo pulmonar izquierdo de aspecto indeterminado. Adenopatías axilares bilaterales. Signos de vesícula en porcelana.